Hallazgos:
Árbol traqueo-bronquial principal permeable. Persiste leve engrosamiento de la pared bronquial. Persiste de similar tamaño de la opacidad en vidrio esmerilado en el segmento posterior del LID, mide 9 mm (imagen 191). Nódulos pulmonares sólidos bilaterales sin cambios; el nódulo del segmento anterior del LSD mide 3 mm (imagen 92), y el del segmento basal lateral del LII mide 4 mm (imagen 212). No se aprecia imágenes de condensación. Enfisema pulmonar paraseptal sustancial. El engrosamiento nodular de 6 mm descrito en el enfisema paraseptal del segmento posterior del LSD (imagen 94) no presenta cambios significativos respecto a estudio previo. Persiste tenue retículo subpleural. Superficies pleurales y pericardio sin alteraciones. Corazón de tamaño normal. Calcificaciones coronarias. Grandes vasos mediastínicos de trayecto y calibre normales. Ateromatosis aórtica. No se observa linfonodos mediastínicos aumentados de tamaño. Esqueleto torácico sin lesiones traumáticas ni infiltrativas evidentes. Disminución difusa de la densidad hepática, compatible con esteatosis

Impresión diagnóstica:
Nódulos pulmonares bilaterales, de aspecto indeterminado, sin cambios. Estabilidad de la opacidad en vidrio esmerilado en el LID. Enfisema pulmonar. Ateromatosis aortocoronaria.